TC de tórax

Descripción de hallazgos:
Tráquea y bronquios permeables, de calibre conservado. Parénquima pulmonar de estructura normal, sin nódulos ni focos de condensación. Superficies pleurales normales. Grandes vasos de trayecto y calibre conservado. Disminución significativa de calibre del tronco venoso braquio cefálico derecho, con circulación colateral en la pared torácica, hallazgo que era visible en examen anterior del año 2009. Nódulo de pared torácica izquierda de 16 mm de diámetro, que no estaba presente en el estudio anterior. No se observan lesiones óseas.

Impresión diagnóstica:
Nódulo de pared torácica izquierda. Trombosis venosa crónica de tronco braquio cefálico derecho.